Hallazgos:
Árbol tráqueo-bronquial principal permeable. Grandes vasos mediastínicos de trayecto normal. La aorta ascendente mide 42 mm. y la descendente 27 mm. El tronco de la arteria pulmonar mide 22 mm. Catéter venoso subclavio izquierdo con extremo distal a nivel de vena cava superior. Calcificación a nivel de la válvula aórtica. Pulmones bien insuflados, sin imágenes de condensación. La mayoría de los nódulos no presentan variaciones. Un nódulo ubicado en el segmento basal anterior ha aumentado levemente, mide 5 mm. (medía 4)} y otro en el segmento basal lateral derecho que mide 4 y medía 3 mm No se observa derrame pleural. No se observa linfonodos mediastínicos aumentados de tamaño. Corazón de tamaño normal.

Impresión:
Control de nódulos pulmonares con discreto aumento de tamaño de 2 de ellos.